Informe de TC de tórax
Hallazgos: Árbol tráqueo-bronquial principal permeable. Imagen nodular en tercio inferior de la traquea que puede corresponder a secreción. Esófago levemente dilatado. Pulmones hipoinsuflados, no se observan imágenes de condensación. Nódulo de 5mm en el segmento lateral del lóbulo medio y uno de 4 mm en el segmento posterior del lóbulo superior derecho. Finas imágenes de retículo intralobulillar bibasal de distribución subpleural en regiones posteriores asociado a engrosamiento septal. No se observa derrame pleural. Grandes vasos mediastínicos de trayecto normal. Tronco de arteria pulmonar dilatada, mide 31mm. Placas de ateroma calcificadas de aorta torácica. Adenopatías prevasculares, preaorticas, pretraqueales inferiores derechas, paraesofágicas, retrocurales e hiliares bilaterales de hasta 15mm de diámetro y conglomerado de linfonodos subcarinales de hasta 22mm. Linfonodos axilares izquierdas de hasta 15 mm, Corazón de tamaño aumentado. Dudosa lesión lítica en cuerpo de T6.
Impresión: Múltiples adenopatías mediastinicas. Pequeños nodulos pulmonares de naturaleza indeterminada. Engrosamiento septal de predominio en lóbulo inferior derecho que pude correponder a congestión pulmonar o a invasión del conectivo linfático. Dilatación de arteria pulmonar. Ateromatosis cálcica de aorta torácica. Dudosa lesión lítica en cuerpo de T6 que se sugiere estudiar dirigidamente.